TC DE TÓRAX
HALLAZGOS: Tráquea y bronquios principales permeables. Aumento del diámetro anteroposterior de la tráquea, como se observa en casos de enfermedad obstructiva. Engrosamiento de paredes bronquiales en las regiones lobares y segmentarias. Moderado a severo enfisema pulmonar centrolobulillar y paraseptal, mayor en las regiones superiores de ambos pulmones. Bandas lineales de aspecto residual en los ápices pulmonares. No se observan nódulos ni focos de condensación. Superficies pleurales sin alteraciones. Ateromatosis aórtica y de troncos supraaórticos. Corazón de tamaño normal. Ateromatosis de arterias coronarias. Arteria pulmonar principal aumentada de calibre, mide 3.2 cm de diámetro, lo que sugiere una hipertensión pulmonar secundaria.
IMPRESIÓN: Moderado enfisema pulmonar bilateral. Ateromatosis aórtica y de arterias coronarias. Posible hipertensión pulmonar secundaria.